Tomografía computada de tórax
Hallazgos: Se logra adecuado contraste a nivel de arteria pulmonar y ramas segmentarias. No se observan defectos de llene sugerentes de trombos. Arteria pulmonar a nivel de la bifurcación de calibre normal, mide 28 mm. Cámaras cardiacas de tamaño normal, con relación VD/VI menor a 1. Grandes vasos mediastínicos de trayecto y calibre normal. Ateromatosis aóritca. Árbol tráqueo-bronquial principal permeable. No se observa imágenes de condensación. No hay derrame pleural. No se aprecian linfonodos mediastínicos aumentados de tamaño. Lesión exofítica renal superior izquierda de 26 mm, indeterminada.
Impresión: Examen negativo para tromboembolismo pulmonar. Ateromatosis aórtica. Lesión renal izquierda de naturaleza indeterminada.